Tomografía computada de tórax

Descripción de hallazgos:
Neumotórax izquierdo de leve cuantía, menor que en radiografía reciente, tubo de drenaje ingresando por vía intercostal con su extremo distal a nivel del vértice. Cánula de traqueostomía bien posicionada. Tráquea y bronquios principales permeables y sin lesiones endoluminales, bronquiectasias cilíndricas en ambos lóbulos inferiores y superiores sin variación. Persisten focos de condensación con disminución de volumen de ambos lóbulos inferiores mayor a derecha sin variación. Persiste un compromiso pulmonar difuso caracterizado por aumento de la densidad en vidrio esmerilado, áreas de distorsión de la arquitectura en banda que predomina en la región anterior de los lóbulos superiores y leve enfisema sin variación. Derrame pleural bilateral de leve cuantía mayor a derecha. Esófago torácico de características normales con sondas (dos en su interior ). Adenopatías mediastínicas paratraqueales inferiores y aorto pulmonar.

Impresión diagnóstica:
Control de distress respiratorio sin variaciones significativas en cuanto al cuanto al compromiso pulmonar respecto a estudio previo. Derrame pleural izquierdo de menor cuantía que en estudio previo, el derecho está estable. Neumotórax izquierdo leve.